Informe de TC de tórax

Hallazgos:
Examen técnicamente adecuado, con buena opacificación de la arteria pulmonar y sus ramas. No se observan defectos de llene en el árbol arterial pulmonar compatibles con trombos. Tronco de la arteria pulmonar de diámetro conservado. Cámaras cardiacas de tamaño conservado, con relación VD/VI < 1. Grandes vasos mediastínicos de calibre conservado. Múltiples adenopatías mediastínicas, sin cambios evidentes. Derrame pleural bilateral de moderada-severa cuantía bilateral, mayor a derecha. En comparación con estudio previo se observa menor derrame a izquierda y progresión del derrame pleural derecho. Árbol traqueo-bronquial principal permeable. Atelectasias que comprometen prácticamente la totalidad de ambos lóbulos inferiores. Esqueleto torácico sin lesiones. Gran masa retroperitoneal parcialmente caracterizable. Ascitis.

Impresión:
Examen sin evidencias de tromboembolismo pulmonar. Derrame pleural bilateral de moderada severa cuantía, mayor a derecha, con atelectasia prácticamente completa de ambos lóbulos inferiores. Adenopatías mediastínicas sin cambios.